Hallazgos:
Se logra adecuado contraste a nivel de arteria pulmonar y ramas segmentarias. No se observan defectos de llene sugerentes de trombos. Arteria pulmonar a nivel de la bifurcación de calibre normal, mide 28 mm. Cámaras cardiacas de tamaño normal, sin desviación de septo y con relación VD/VI menor a 1. Aorta tóracica de calibre y trayecto normal, con algunas placas parietales. Ateromatosis de arterias coronarias. Árbol tráqueo-bronquial principal permeable. Engrosamiento difuso de paredes bronquiales y de la traquea, de contorno liso. Bandas atelectásicas bibasales y en segmento lingular. No se observan imágenes de condensación. Quiste de 25 mm en segmento basal posterior de LID. No se observa derrame pleural. No se observa linfonodos mediastínicos aumentados de tamaño.

Impresión diagnóstica:
Examen negativo para tromboembolismo pulmonar. Moderados signos inflamatorios bronquiales y de la traquea. Bandas atelectásicas bilaterales. Ateromatosis aórtica y de de arterias coronarias.